Tomografía computada de tórax
Hallazgos: Tubo traqueal bien situado a 48 mm de la carina, con lumen permeable. Patrón en vidrio esmerilado bilateral multifocal de distribución principalmente peribroncovascular y perihiliar, asociado a un tenue engrosamiento septal interlobulillar y algunas áreas de relleno alveolar. Foco de condensación de los segmentos basal posterior y basal lateral del LID, asociado a derrame pleural bilateral mayor a izquierda y atelectasia subsegmentaria basal izquierda. Engrosamiento pleural principalmente en las regiones póstero-laterales de ambas bases pulmonares y una placa calcificada de la pleura diafragmática derecha sugerentes de enfermedad pleural por asbesto. Pericardio sin alteraciones. Corazón de tamaño normal. Calcificaciones en los velos valvulares aórticos y ateromas calcificados de arteria coronaria izquierda. Grandes vasos mediastínicos de calibre y trayecto conservados. Placas ateromatosas calcificadas de pared aórtica, torácica y abdominal. El tronco de la arteria pulmonar mide 20 mm. Catéter venoso central subclavio derecho con extremo distal en vena braquiocefálica derecha. No se observan linfonodos mediastínicos aumentados de tamaño. Sonda enteral con extremo distal en estómago. No se observan lesiones traumáticas ni destructivas en el esqueleto torácico. Dos cuerpos óseos corticados adyacentes a la base de la coracoides izquierda. Porciones visibles de la vesícula biliar impresionan con sobredistensión y se observa además edema periportal. Se observan dos burbujas en las partes blandas de la región subclavicular izquierda, de carácter inespecífico.
Impresión diagnóstica: Foco de condensación del LID. Patrón en vidrio esmerilado perihiliar, tenue engrosamiento septal y focos de relleno alveolar que pueden estar en contexto de un síndrome de distress respiratorio del adulto. Derrame pleural bilateral y atelectasia subsegmentaria izquierda. Engrosamiento pleural bilateral y placa calcificada diafragmática derecha que pueden estar en contexto de enfermedad pleural por asbesto. Ateromatosis aórtica, de vasos supraaórticos y arteria coronaria izquierda. Edema periportal y sobredistensión vesicular.